Informe de TC de tórax
Antecedentes: Linfoma no Hodgkin, seguimiento, tratamiento quirúrgico, radio y quimioterapia. No se cuenta con tomografías previas.
Hallazgos: Vía aérea principal permeable. No se observa focos de condensación. Densidades reticulares y en banda pulmonares subpleurales bilaterales de predominio basal, sin bronquiolectasias por tracción ni panalización. Pequeño nódulo de 4 mm subpleural en el segmento basal lateral del lóbulo inferior derecho (imagen 295), inespecífico. Pequeño quiste enfisematoso en el lóbulo superior derecho. No se observa derrame pleural. Placas pleurales calcificadas bilaterales, de distribución simétrica, con compromiso de la superficie diafragmática derecha. Grandes vasos mediastínicos permeables y calibre conservado. Extensas placas de ateroma parietales aórticas parcialmente calcificadas. Corazón de tamaño normal. Calcificaciones coronarias. No se observa derrame pericárdico. Pequeña hernia hiatal por deslizamiento. Tiroides aumentada de tamaño, con nódulos bilaterales. Reservorio de quimioterapia subcutáneo pectoral derecho, con extremo distal de catéter en vena cava superior. No se observa adenopatías mediastínicas, hiliares ni axilares. Linfonodos calcificados axilares derechos. Esqueleto torácico sin lesiones infiltrativas.
Impresión: Sin evidencias de diseminación o recidiva de enfermedad de base. Placas pleurales calcificadas compatibles con enfermedad pleural relacionada a asbesto. Compromiso pulmonar fibroso bilateral, que plantea los diagnósticos diferenciales de enfermedad pulmonar relacionada a asbesto y toxicidad secundaria a drogas. Ateromatosis aortocoronaria. Bocio nodular.